Descripción de hallazgos: Examen técnicamente adecuado, con buena opacificación de la arteria pulmonar y sus ramas. No se observan defectos de llene en el árbol arterial pulmonar compatibles con trombos. Tronco de la arteria pulmonar de 23 mm de diámetro. Cámaras cardiacas de tamaño conservado, con relación VD/VI < 1. Grandes vasos mediastínicos sin alteraciones. Tenues placas calcificadas ateromatosas en vasos supraorticos y aorta abdominal. No se observan linfonodos mediastínicos aumentados de tamaño. Superficies pleurales y pericardio sin alteraciones. Árbol traqueo-bronquial principal permeable. Pulmones adecuadamente insuflados, sin imágenes de condensación Atelectasia en el segmento lingular inferior. Nódulos pulmonares (3) bilaterales de hasta 5 mm (imagenes 163,104 y 244). Esqueleto torácico sin lesiones traumáticas ni infiltrativas evidentes Tiroides aumentada de tamaño a expensas de nódulos.
Impresión: Examen sin evidencias de tromboembolismo pulmonar. Atelectasia en el segmento lingular inferior. Nódulos pulmonares bilaterales, de naturaleza indeterminada. Bocio multinodular